Tomografía computada de tórax
Hallazgos: Árbol tráqueo-bronquial principal permeable. Grandes vasos mediastínicos de trayecto y calibre normal. Pulmones bien insuflados, sin sombras de condensación ni nódulos. No se observa derrame pleural. No se observa linfonodos mediastínicos aumentados de tamaño. Corazón de tamaño normal. Nódulo denso de 8 mm de diámetro de contornos mal definidos en el celular subcutáneo de la pared torácica anterior a nivel del cuarto arco costal anterior derecho. Nódulo de 18 mm de diámetro de contornos mal definidos en el celular subcutáneo de la pared dorsal izquierda de aspecto inespecifico.